Informe de TC de tórax

Hallazgos:
Árbol tráqueo-bronquial principal permeable. Pulmones bien insuflados, sin imágenes de condensación ni nódulos. Quiste pulmonar de 11 mm. en segmento superior de LID, sin variaciones respectos a examen previo. No se observa derrame pleural. Grandes vasos mediastínicos de trayecto y calibre normales. Aorta ascendente mide 30mm, y su porción descendente alcanza los 27 mm. El tronco de la arteria pulmonar mide 27 mm. No se observa linfonodos mediastínicos aumentados de tamaño. Corazón de tamaño normal. Catéter venoso subclavio izquierdo con extremo distal en VCS.

Impresión diagnóstica:
Examen sin hallazgos sugerentes de diseminación intratoracica.